DESCRIPCIÓN DE HALLAZGOS:
Examen técnicamente adecuado, con buena opacificación de la arteria pulmonar y sus ramas. No se observan defectos de llene en el árbol arterial pulmonar compatibles con trombos. Tronco de la arteria pulmonar de 30 mm de diámetro. Cámaras cardiacas de tamaño conservado, con relación VD/VI < 1. Grandes vasos mediastínicos sin alteraciones. No se observan linfonodos mediastínicos aumentados de tamaño. Leve derrame pleural bilateral. Han aparecido múltiples zonas parcheadas de relleno alveolar, con áreas de vidrio esmerilado y engrosamiento septal, de distribución difusa, algunas confluentes hacía las porciones medias y superiores de ambos pulmones. Esqueleto torácico sin lesiones traumáticas ni infiltrativas evidentes.

IMPRESIÓN:
Examen sin evidencias de tromboembolismo pulmonar. Los hallazgos descritos a nivel pulmonar pueden estar en el contexto de una hemorragia alveolar, edema pulmonar o infección, y menos probablemente de una neumonía eosinofílica.